INFORME DE TC DE TÓRAX

HALLAZGOS:
Árbol traqueo bronquial central permeable. Nódulos pulmonares sólidos en segmento anterior del lóbulo superior y basal posterior del lóbulo inferior a derecha de 5 mm y en segmento basal lateral del lóbulo inferior izquierdo (2) de 3 mm y 4 mm. Algunas opacidades nodulares en vidrio esmerilado en el lóbulo inferior izquierdo, la mayor de 6 mm en el segmento basal anteromedial. Opacidades lineales y en vidrio esmerilado periféricas en el lóbulo inferior derecho, inespecíficas. No se observo imágenes de condensación. Superficies pleurales lisas. Corazón de tamaño normal alto. Pericardio sin alteraciones. Grandes vasos mediastínicos de calibre conservado, el tronco de la arteria pulmonar mide 24 mm. No se observa linfonodos mediastínicos aumentados de tamaño. Esqueleto óseo sin alteraciones.

IMPRESIÓN:
Nódulos pulmonares bilaterales de naturaleza indeterminada.